Hallazgos: Vía aérea principal permeable. Pequeño divertículo traqueal superior derecho. No se observa imágenes de condensación. Nódulo pulmonar sólido de 10 mm en segmento apical de lóbulo superior derecho, lobulado, con broncograma aéreo y vidrio esmerilado periférico. Otras opacidades nodulares pequeñas de menos de 5 mm de aspecto benigno. Pequeños nódulos pulmonares bilaterales menores de 4 mm. No se observa derrame pleural ni neumotórax. Grandes vasos mediastínicos de trayecto y calibre normales, con placas de ateroma calcificadas parietales aórticas. Corazón de tamaño normal. Calcificaciones en el plano valvular aórtico. No se observa linfonodos mediastínicos mayores de 10 mm. Linfonodo de 8 mm en el hilio hepático.
Impresión diagnóstica: Nódulo en el lóbulo superior derecho sospechoso de una lesión neoplásica. Ateromatosis cálcica aórtica.